TC DE TÓRAX
HALLAZGOS: Árbol traqueobronquial principal permeable. Leve engrosamiento de las paredes bronquiales. Bronquiectasis cilíndricas bibasales. Parénquima pulmonar sin imágenes de condensación. Leve reticulado subpleural periférico que persiste con el paciente en prono. Múltiples nódulos sólidos de predominio periférico en ambos campos pulmonares de contornos bien delimitados, hasta 6 mm. No se aprecia derrame. Pericardio sin alteraciones. Corazón de tamaño normal. Grandes vasos mediastínicos de trayecto y calibre normales. Algunas placas calcificadas aórticas y en el territorio coronario izquierdo. No se observa linfonodos mediastínicos aumentados de tamaño. Pequeña hernia hiatal por deslizamiento. Sin lesiones óseas traumáticas ni destructivas. Incidentalmente de aprecia algunas calcificaciones hepáticas.
IMPRESIÓN: Leve reticulado subpleural basal bilateral que sugiere enfermedad pulmonar intersticial inicial Bronquiectasias cilíndricas basales. Pequeños nódulos pulmonares bilaterales inespecíficos. Podrían estar en contexto de su enfermedad. Por seguridad se sugiere controlar. Ateromatosis aórtica. Hernia hiatal.